Informe de TC de tórax

Hallazgos:
Examen técnicamente adecuado, con buena opacificación de la arteria pulmonar y sus ramas. No se observan defectos de llene en el árbol arterial pulmonar compatibles con trombos. Tronco de la arteria pulmonar de calibre normal, mide 28 mm de diámetro. Cámaras cardiacas de tamaño conservado, con relación VD/VI < 1. Restantes grandes vasos mediastínicos sin alteraciones. Leve ateromatosis aórtica. Linfonodos subcarinales parcialmente calcificados de hasta 18 mm. Leve derrame pleural bilateral, mayor a derecha. No se observa derrame pericárdico. Árbol traqueo-bronquial principal permeable, con engrosamiento del intersticio peribroncovascular. Mínimo enfisema pulmonar paraseptal y centrolobulillar en LSD. Relleno alveolar y áreas de vidrio esmerilado parcheadas en la sporciones más declive de ambos lóbulos inferiores, y segmento posterior del LSD, asociado a discreto engrosamiento septal mayor hacia las bases. Engrosamiento y leve cantidad de líquido intercisural. Espondilosis dorsal. Incidentemente, se observan algunos divertículos de colon, sin signos de complicación.

Impresión:
Examen sin evidencias de tromboembolismo pulmonar. Áreas parcheadas de relleno alveolar y vidrio esmerilado de predominio bibasal, asociado a engrosamiento del intersticio axial y periférico, y leve derrame pleural bilateral, que impresionan en contexto de congestión pulmonar. Linfonodos subcarinales parcialmente calcificados, inespecíficos.